Hallazgos: Árbol traqueobronquial principal permeable. Pulmones adecuadamente insuflados, tenues opacidades centrolobulillares en lóbulos superiores y mínimo enfisema. No observo nódulos pulmonares sospechosos. Superficies pleurales, pericardio sin alteraciones. Corazón y grandes vasos mediastino de calibre y trayecto normal, no hay adenopatías o masas mediastínicas.
Impresión: Sin evidencia de diseminación torácica. Bronquiolitis respiratoria y mínimo enfisema, entidades vinculadas al hábito tabáquico.